INFORME DE TC DE TÓRAX
HALLAZGOS: Árbol tráqueo-bronquial principal permeable. Múltiples masas y nódulos pulmonares sólidos, bilaterales, redondeados, de contornos bien definidos, distribuidos al azar, que miden entre 5 y 45 mm. Se miden 5 de ellos de mayor tamaño ubicados en los siguientes segmentos: · Anterior del LSD: 42 mm. · Superior del LID: 41 mm. · Posterior del LID: 45 mm. · Superior del LII: 45 mm · Posterior del LII: 36 mm. No observo imágenes de condensación. Grandes vasos mediastínicos de trayecto y calibre normal. Tronco de arteria pulmonar mide 27mm. Aorta ascendente mide 29mm. y su porción descendente mide 26 mm. No se observa derrame pleural. No se observa linfonodos mediastínicos aumentados de tamaño. Corazón de tamaño normal.
IMPRESIÓN: Masas y nódulos pulmonares bilaterales compatibles con implantes secundarios.